Descripción de hallazgos: Árbol traqueo-bronquial principal permeable. Pequeños nódulos calcificados traqueales sin cambios respecto estudio previo. No se observan imágenes de condensación ni nódulos sospechosos. Superficies pleurales y pericardio sin alteraciones. Corazón de tamaño normal. Ateromatosis aórtica y coronaria. Imagen de stent en arterias circunfleja y coronaria derecha. Grandes vasos mediastínicos de calibre normales. No se observan linfonodos mediastínicos aumentados de tamaño. Espondilosis dorsal. No se observan lesiones óseas destructivas.
Impresión: Sin evidencia de compromiso neoplásico secundario en tórax.